Hallazgos: Flap de disección con punto de entrada inmediatamente distal a la emergencia de la arteria subclavia izquierda, extendiéndose hasta la aorta infrarrenal, sin evidenciar el punto de salida en este estudio. El flap completa la circunferencia de la aorta a nivel del punto de entrada, determinado imagen de saliente de perfil en la porción inferior del arco aórtico, correspondiente a parte del lumen falso, la aorta alcanza un diámetro de 42 mm a este nivel, disminuyendo a distal. No se observa compromiso de la aorta ascendente ni de los troncos supraaórticos. Las arterias bronquiales, tronco celíaco, mesentérica superiorrenal y renal derecha, nacen desde el lumen verdadero, el cual se encuentra comprimido por el lumen falso, determinando un retardo en la captación del medio de contraste del riñón derecho. La arteria renal izquierda nace del lumen falso. El flap de disección se extiende disecando la arteria mesentérica superior. No se observa trombosis del lumen falso. Placas de ateroma cálcicas en la pared de aorta abdominal. No se observa derrame pleural ni colecciones mediastínicas. Tronco de la arteria pulmonar de 24 mm de diámetro. Corazón de tamaño normal. No se observa derrame pericárdico. Calcificaciones coronarias. Linfonodos mediastínicos de tamaño normal. Árbol traqueo-bronquial principal permeable, con algunas secreciones mucosas a nivel traqueal. Discreto engrosamiento de las paredes bronquiales. Enfisema paraseptal sustancial y centrolobulillar moderado. Tenues opacidades en vidrio esmerilado subpleurales más evidentes en segmentos posteriores de lóbulos superiores, con algunas imágenes quísticas asociadas. Foco de atenuación en vidrio esmerilado peribroncovascular en el segmento anterior del lóbulo superior derecho. Nódulo sólido subpleural de 6 mm en LM que impresiona corresponder a linfonodo intrapulmonar. No se observa nódulos sospechosos. Esqueleto torácico sin lesiones.
Impresión: Disección aórtica Standford B con las características descritas, que determina compresión dinámica del lumen falso y subsecuente menor perfusión renal derecha. Ateromatosis aorto-coronaria. Enfisema panlobar y signos de neumonía intersticial descamativa asociada al hábito tabáquico. Foco de vidrio esmerilado en LSD, que impresiona de origen infeccioso/inflamatorio.